Informe de TC de tórax

Hallazgos:
Vía aérea principal permeable. No se observa focos de condensación ni nódulos pulmonares mayores de 4 mm. Derrame pleural laminar derecho. Grandes vasos mediastínicos permeables y de calibre conservado. Corazón de tamaño normal. No se observa derrame pericárdico. Linfonodos retrocrurales bilaterales de morfología redondeada de hasta 8 mm. Pequeño linfonodo hiliar derecho de 5 mm, inespecífico. Alteración difusa de la densidad del esqueleto torácico, con compromiso osteolítico, sin evidentes lesiones traumáticas.

Impresión diagnóstica:
Derrame pleural laminar derecho. Adenopatías retrocrurales. Compromiso óseo difuso torácico de aspecto secundario.